Informe de TC de tórax

Hallazgos:
Árbol tráqueo bronquial permeable. Dilatación bronquial cilindrica en lobulo superior derecho, lobulo medio y lingula, que se asocia con engrosamiento peri bronquial, opacidades intrabronquialsugerentes de impactación mucoide e imágenes en árbol en brote. Bandas fibróticas en los segmentos basales de ambos lóbulos inferiores. Banda atelectásica en el segmento lingular. No se observan nódulos pulmonares mayores a 3 mm. Placas pleurales calcificadas en el aspecto póstero lateral del tercio medio del hemitórax derecho. No se observa derrame pleural. Grandes vasos mediastínicos de calibre normal. Corazón de tamaño normal. Mediastino sin alteraciones. Calcificaciones parietales aórticas. Linfonodo subcarinal de 8 mm con hilio graso.

Impresión:
Enfermedad de la vía aérea de origen probablemente infeccioso de predominio en lóbulos medio, lingula y superior derecho. Por el patrón en árbol en brote se sugiere descarta infeccion por micobacteria entre otras posibilidades. Bandas fibróticas basales en ambos lóbulos inferiores. Placas pleurales calcificadas a derecha.